TC de tórax

Hallazgos:
Grandes vasos mediastínicos de calibre conservado. Placas de ateroma calcificadas parietales en la raíz y en el arco aórticos. Corazón de tamaño normal. Calcificación del anillo mitral y calcificaciones en arteria coronaria descendente anterior. El score de calcio coronario es de 30.8 UA. No se observa derrame pericárdico. Linfonodos mediastínicos de tamaño normal. Vía aérea principal permeable. No se observa focos de condensación ni nódulos pulmonares sospechosos. Pequeño nódulo de 4 mm en el segmento apical del lóbulo superior derecho (imagen 82, serie 3). No se observa derrame pleural. Esqueleto torácico sin lesiones infiltrativas. Cambios degenerativos glenohumerales bilaterales.

Impresión:
Ateromatosis aortocoronaria. Índice de calcio de 30,8 UA (bajo riesgo).